Hallazgos:
Árbol tráqueo-bronquial principal permeable. Pulmones sin focos de condensación ni nódulos mayores de 4 mm. Atelectasias parciales en lóbulos inferiores y língula. No se observa derrame pleural. No se observa linfonodos mediastínicos aumentados de tamaño. Corazón de tamaño normal. Grandes vasos mediastínicos de trayecto y calibre normal.

Impresión:
Atelectasias parciales en lóbulos inferiores y língula.